TC DE TÓRAX

HALLAZGOS:
Árbol tráqueo-bronquial principal permeable. Pequeño divertículo traqueal posterolateral derecho de 5 mm. En la región paratraqueal derecha alta hay un engrosamiento con densidad partes blandas mal delimitado de 10 mm de espesor, con aspecto sugerente de hematoma mediastínico. Grandes vasos mediastínicos de trayecto y calibre normal. Tronco de la arteria pulmonar mide 24 mm. Derrame pleural bilateral, moderado a derecha y leve a izquierda. Atelectasia subsegmentaria en el lóbulo inferior derecho. Nódulo 4 mm lóbulo superior izquierdo (imagen 69). No se observa imágenes categóricas de condensación. No se observa linfonodos mediastínicos aumentados de tamaño, algunos de estos calcificados. Corazón de tamaño normal. No se observa derrame pericardico. Esqueleto torácico sin lesiones infiltrativas ni traumáticas. Cambios degenerativos en la columna dorsal. Tiroides aumentada de tamaño, con pequeñas imágenes hipodensas en ambos lóbulos.

IMPRESIÓN DIAGNÓSTICA:
Imagen sugerente de hematoma mediastínico paratraqueal alto derecho, se sugiere controlar. Derrame pleural bilateral, moderado a derecha y leve a izquierda. Atelectasia subsegmentaria en el lóbulo inferior derecho. Bocio y nódulos tiroideos.